Informe de TC de tórax

Hallazgos:
Árbol traqueo-bronquial principal permeable. Leve dilatación y engrosamiento de las paredes bronquiales. Tenues focos de vidrio esmerilados a nivel del segmento posterior del LSD, de distribución peribroncovasculares. Atelectasias subsegmentarias basales a izquierda. Imágenes con aspecto de cambios fibrocicatriciales en el segmento anterior del LSI. Nódulo pulmonar con gran base de implantanción pleural ubicado entre el segmento basal posterior y basal lateral del LID, de aproximadamente 23 mm de diámetro (imagen 225). El nódulo presenta discreto compromiso del tejido adiposo subpleural. No se identifican otros nódulos de aspecto sospechoso. No se observa derrame pleural. Leve derrame pericárdico. Corazón de tamaño normal. El tronco de la arteria pulmonar mide 30 mm. El resto de los grandes vasos mediastínicos de trayecto y calibre normales. No se observan linfonodos mediastínicos aumentados de tamaño. Linfonodo paracardiaco prominente, mide hasta 6 mm. Adenopatía cervical inferior izquierda de 10 mm. Imágenes escleroticas sugerentes de focos de enostosis a nivel del 8° arco costal posterior izquierdo, cabeza humeral derecha y apófisis transversa derecha de C7. Esqueleto torácico sin lesiones traumáticas ni infiltrativas evidentes.

Impresión:
Tenes focos de vidrio esmerilado en el LSD, posiblemente de origen inflamatorio-infeccioso. Nódulo pulmonar basal derecho.. Aumento de calibre del tronco de la arteria pulmonar lo que puede estar en contexto de hipertensión pulmonar.